Descripción de hallazgos:
Tráquea y bronquios principales permeables y de calibre normal. En el segmento posterior del lóbulo inferior derecho se observa una opacidad pseudo nodular de 12 mm, que puede corresponder a una lesión residual. No se observan las imágenes nodulares. No observo focos de condensación ni signos de compromiso intersticial. En el mediastino los grandes vasos presentan configuración y caibre conservado. Corazón de tamaño normal. No se observan linfonodos mediastínicos o hiliares aumentados de tamaño.

Impresión:
Opacidad pseudonodular basal derecha inespecífica, que puede corresponder a una lesión cicatricial residual.